TOMOGRAFÍA COMPUTADA DE TÓRAX

DESCRIPCIÓN DE HALLAZGOS:
Árbol traqueobronquial principal permeable. No se observan focos de condensación ni nódulos sospechosos. Superficies pleurales y pericardio sin alteraciones. Corazón de tamaño normal. Grandes vasos mediastínicos de trayecto y calibre normal. No se observan linfonodos mediastínicos aumentados de tamaño. Cambios postquirúrgicos de bypass gástrico con ascenso parcial de la gastro-yeyuno anastomosis y del fondo gástrico remanente al tórax a través de una hernia hiatal. Esófago de calibre normal, con abundante contenido líquido. Esqueleto torácico sin evidencia de lesiones de aspecto agresivo.

IMPRESIÓN:
Hernia hiatal.